Tomografía computada de tórax
Descripción de hallazgos: Se logra adecuada representación del tronco de arteria pulmonar y de arterias a este nivel subsegmentario. No se identifica defectos de llene compatibles con trombosis. El tronco de la arteria pulmonar es de calibre conservado, mide hasta 24 mm. La relación ventrículo derecho ventrículo izquierdo es igual a 1. Aumento del tamaño cardíaco. Aorta permeable, de calibre conservado, con placa de ateroma calcificada. Se observa ateromatosis cálcica de subclavia izquierda. Arbol tráqueo bronquial principal permeable. Leve enfisema pulmonar Se observa el segmento posterior del lóbulo inferior izquierdo unos pequeños focos atelectásicos subpleural. Se observan algunas bandas atelectásicas bibasales. Se observan algunos nódulos subpleurales bilaterales, algunos calcificados de hasta 4 mm. Nódulo de 3 mm. en segmento anterior del lóbulo superior derecho. Nódulo de 6 mm en el segmento apical del LSD. Linfonodos mediastínicos de tamaño conservado.
Impresión: Examen negativo para tromboembolismo pulmonar. Ateromatosis calcificada de aorta torácica y arteria subclavia izquierda. Leve enfisema pulmonar. Nódulos pulmonares derechos de aspecto indeterminado. Nódulos subpleurales bilaterales. Espondilosis dorsal.